Informe de TC de tórax

Hallazgos:
Vía aérea principal permeable. No se observa focos de condensación ni nódulos mayores de 5 mm. Se ha resuelto el compromiso pulmonar centrolobulillar descrito en examen previo. Bandas parenquimatosas residuales basales izquierdas y líquido laminar pleural basal izquierdo sin cambios. Grandes vasos mediastínicos permeables. Dilatación del tronco arteria pulmonar hasta 41 mm, mayor que en examen previo. Calcificaciones parietales aórticas. Corazón levemente aumentado de tamaño. Prótesis valvular y de raíz aórtica. Extensas calcificaciones coronarias. No se observa adenopatías. Pequeño nódulo hipodenso tiroideo a derecha. Aumento difuso de la densidad del esqueleto, con algunas imágenes hipodensas en cuerpos vertebrales. No se observa fracturas. Alambres de esternotomía continuos.

Impresión:
Resolución del compromiso nodular y alveolar. Signos de hipertensión pulmonar. Ateromatosis aortocoronaria. Pequeño nódulo tiroideo derecho. Compromiso esclerótico óseo difuso, descrito previamente.